Tomografía computada de tórax
Antecedentes clínicos: Síndrome consuntivo.
Hallazgos: Tráquea y bronquios permeables. Enfisema pulmonar centrolobulillar y paraseptal mayor en las regiones medias y superiores. Escaso vidrio esmerilado predominio basal, sin dilatación bronquial o panalización. No se observan focos de condensación ni nódulos sospechosos. Aorta torácica de tipo de conservado. Placas de ateroma en la pared aórtica con algunas placas irregulares y en arterias coronarias. Placa levemente estenótica en origen de la subclavia izquierda. Corazón de tamaño normal Linfonodos mediastínicos levemente aumentados de tamaño, de hasta 10 mm. No se observan adenopatías cervicales inferiores y/o axilares. Cambios degenerativos de columna. No observo lesiones óseas destructivas.
Impresión: Enfisema pulmonar. Aterosclerosis aórtica y coronaria.